Informe de TC de tórax
Hallazgos: Examen técnicamente adecuado, con buena opacificación de la arteria pulmonar y sus ramas. No se observan defectos de llene en el árbol arterial pulmonar compatibles con trombos. Tronco de la arteria pulmonar de 22 mm de diámetro. Cámaras cardiacas de tamaño conservado, con relación VD/VI < 1. No se observa derrame pericárdico. Grandes vasos mediastínicos de trayecto y calibre habitual. No se observan linfonodos mediastínicos aumentados de tamaño. Superficies pleurales sin alteraciones. Árbol traqueo-bronquial principal permeable. Pulmones adecuadamente insuflados, sin imágenes de condensación ni opacidades en vidrio esmerilado. Nódulo pulmonar subsólido de 6 mm en el segmento basal anterior del LID (imagen 243). Esqueleto torácico sin lesiones de aspecto agresivo.
Impresión: Examen negativo tromboembolismo pulmonar o neumonía. Nódulo subsólido en LID, inespecífico en ausencia de factores de riesgo.